Informe de TC de tórax
Hallazgos: Árbol tráqueo bronquial principal permeable, con 3 pequeños traqueoceles posteriores derechos. Las bronquiectasias bilaterales, atelectasia parcial cicatricial del lóbulo superior derecho, e impactación mucosa no muestran cambios significativos. Han aumentado las imágenes de impactación mucosa en el LID y el engrosamiento bronquial. Los focos de relleno alveolar en el LID han disminuido discretamente y los nódulos centrolobulillares bilaterales con morfología de “árbol en brote” persisten. Banda atelectásica subsegmentaria basal derecha. Superficies pleurales y pericardio sin alteraciones. Ya no es evidente el derrame pleural derecho. Corazón de tamaño normal. Grandes vasos mediastínicos de trayecto y calibre normales. El tronco de la arteria pulmonar mide 23mm de diámetro. No se observan linfonodos mediastínicos aumentados de tamaño. Esqueleto torácico sin lesiones de aspecto agresivo.
Impresión: Bronquiectasias bilaterales, atelectasia parcial cicatricial del LSD y focos de condensación sin cambios significativos. En el diagnóstico etiológico se sugiere considerar una aspergilosis broncopulmonar y micobacterias atípicas. Desaparición del derrame pleural derecho. No se observan hallazgos sugerentes de diseminación secundaria.